INFORME DE TC DE TÓRAX

HALLAZGOS:
Tráquea y bronquios principales permeables. El parénquima pulmonar sin focos de condensación ni nódulos pulmonares. Bandas atelectásicas en el lóbulo medio. Trazas de enfisema pulmonar centrolobulillar. No se observa derrame pleural. Superficies pleurales y pericardio sin alteraciones. Corazón de tamaño conservado. Calcificación de arterias coronarias. Grandes vasos mediastínicos permeables. Dilatación de aorta ascendente y tronco de la arteria pulmonar, sin cambios. Placas de ateroma parcialmente calcificadas en arco aórtico y aorta descendente. No se observan linfonodos mediastínicos mayores a 10 mm. Reservorio de quimioterapia en plano subcutáneo de región pectoral derecha con extremo distal de catéter en vena cava superior. Sin lesiones óseas de aspecto agresivo.

IMPRESIÓN:
Examen sin hallazgos de diseminación torácica. Signos de hipertensión pulmonar. Dilatación de la aorta ascendente. Ateromatosis aortocoronaria.